Hallazgos: Árbol tráqueo-bronquial principal permeable. Grandes vasos mediastínicos de trayecto y calibre normal. Pulmones bien insuflados, sin imágenes de condensación. No se observa derrame pleural. Corazón de tamaño normal. Adenopatías pequeñas mediastínicas, adenopatia subcarinal de 14mm. Adenopatías axilares hasta 14 mm. Masa pleural homogenea en segmento superior del lóbulo inferior y segmento posterior del lóbulo superior derecho, con diámetros mayores de 62mm por 28 mm. Engrosamientos pleurales paravertebrales billaterales y posterior a izquierda. Nódulos de 3 y 4mm y de 3mm subpleural en el lóbulo superior derecho. Imagen quística del lóbulo superior derecho, segmento apical de 5 mm.
Impresión diagnóstica: Las lesiones pleurales y las adenopatías pueden estar en el contexto de una enfermedad linfoproliferativa Nódulos pulmonares pequeños de naturaleza indeterminada